TC DE TÓRAX

HALLAZGOS:
Vía aérea central principal permeable. Extensas opacidades en vidrio esmerilado que predominan en la periferia de ambos lóbulos superiores y en el aspecto posterior del LM y língula. El compromiso de los lóbulos inferiores está determinado en su mayoría por focos de condensación asociados a engrosamiento de los septos, con algunos de estos focos de morfología redondeada. También existen imágenes de condensación en el aspecto posterior del LSD. Grandes vasos mediastínicos de calibre conservado. Tronco de la arteria pulmonar de 29 mm. Superficies pleurales y pericardio sin alteraciones. Corazón de tamaño normal. Algunas adenopatías hiliares derechas de hasta 11 mm. Esqueleto torácico sin lesiones agresivas.

IMPRESIÓN:
Hallazgos altamente sospechosos de neumonía Covid 19.